Hallazgos: Examen con buena opacificación de la arteria pulmonar y sus ramas. En una de las ramas de la arteria para el segmento basal anteromedial del lóbulo inferior izquierdo se identifica un defecto de llene luminal asociado a un leve aumento del diámetro (137). Tronco de la arteria pulmonar tiene un diámetro de 24 mm. Cámaras cardiacas de tamaño conservado, con relación VD/VI < 1. Grandes vasos mediastínicos de calibre y trayecto normales. No se observan linfonodos mediastínicos aumentados de tamaño. El timo presenta un área nodular en su aspecto lateral izquierdo, que mide 24 x 12 mm. Superficies pleurales y pericardio sin alteraciones. Tráquea y bronquios fuentes permeables, de calibre conservado. Pulmones adecuadamente insuflados, sin imágenes de condensación ni nódulos. Esqueleto torácico sin lesiones infiltrativas. El imagen de abdomen superior se aprecia disminución de la densidad del hígado.
Impresión: Signos compatibles con tromboembolismo pulmonar de arteria subsegmentaria izquierda, no se demostró sobrecarga del VD. Nódulo tímico, se sugiere complementar estudio con RM del timo. Esteatosis hepática.